Tomografía computada de tórax

Hallazgos:
Se obtuvo adecuado contraste del territorio arterial pulmonar, no se ve defectos de llene hasta nivel segmentario. Implantofix subclavio izquierdo en vana cava superior Árbol tráqueo-bronquial principal permeable. Pulmones bien insuflados, con una masa de 6.4 x 4.4 cms, bordes irregulares, cavitada, en el segmento posterior del lóbulo superior derecho que contacta e invade la pleura y la costilla adyacente. El parénquima presenta áreas de enfisema paraseptal y centrolobulillar de predominio apical y en segmentos superiores de los lobulos inferiores. Áreas de fibrosis de predominio basal posterior. Derrame pleural laminar izquierdo. Se observan linfonodos mediastínicos aumentados de tamaño aortopulmonar, subcarinal y en hilio derecho, de hasta 10 mm. Corazón de tamaño normal. Gran hernia hiatal. Aorta con calcificaciones parietales. Hígado con dos imágenes hipodensas bien delimitadas en el lóbulo izquierdo.

Impresión:
No se demuestra TEP actual. Lesión tumoral del LSD, con invasión de la pared torácica. Mínimo derrame pleural izquierdo. Enfisema severo asociado a fibrosis.